Descripción de hallazgos:
Tráquea y bronquios permeables. Secreciones en el bronquio fuente derecho. En el lóbulo inferior izquierdo se observa un pequeño foco de relleno alveolar en el segmento posterior asociado a áreas de aumento de densidad en vidrio esmerilado en este mismo lóbulo. Leve condensación subpleural basal posterior derecha. No se observan nódulos pulmonares. La aorta ascendente mide 31 mm y la aorta descendente 27 mm. El tronco de la arteria pulmonar principal mide 28 mm. Corazón de tamaño normal. Placas calcificadas en la aorta y las arterias coronarias. Linfonodos mediastínicos de tamaño normal. Placas pleurales calcificadas bilaterales, de distribución parcheada, algunas de ellas ubicadas en la superficie diafragmática.

Impresión:
Pequeño foco de condensación en el lóbulo inferior izquierdo que puede estar dado por un proceso infeccioso incipiente o aspiración. Enfermedad pleural relacionada al asbesto. Ateromatosis aórtica y de arterias coronarias.